Informe de TC de tórax

Hallazgos:
Persiste los signos de una enfermedad pulmonar intersticial fibrosa, bilateral, con áreas de reticulado, bronquiectasias por tracción y disminución de volumen que predominan en las bases pulmonares. Al comparar con estudio previo los focos de compromiso tienen menor densidad pero similar extensión. No han aparecido focos de condensación o panalización. No se observa nódulos sospechosos. No se observa derrame pleural. Grandes vasos del mediastino y corazón sin cambios. El tronco de la arteria pulmonar mide 29 mm. Leve derrame pericárdico. No se observan adenopatías hiliares o mediastínicas. Linfonodos axilares aumentados de tamaño, sin cambios al comparar con estudio previo. No se observa lesiones óseas destructivas.

Impresión:
Enfermedad pulmonar intersticial fibrosa secundaria a colagenopatía, sin signos de progresión radiológica significativa.